Informe de TC de tórax
Hallazgos: Árbol tráqueo-bronquial principal permeable. No se observa foco de condensación ni nódulos sospechosos. Mínimo enfisema centrolobulillar. No se observa derrame pleural. Superficies pleurales lisas. Corazón de tamaño normal. Grandes vasos mediastínicos calibre normal. No se observa linfonodos mediastínicos aumentados de tamaño. Nódulo tiroideo derecho hipodenso de 7 mm. Esqueleto torácico sin alteraciones significativas.
Impresión: Examen sin evidencias de diseminación torácica. Mínimo enfisema pulmonar. Nódulo tiroideo derecho.